Informe de TC de tórax

Hallazgos:
Vía aérea principal permeable. Escaso engrosamiento septal liso en el lóbulo superior izquierdo. Mejor expansión del parénquima pulmonar basal izquierdo y atelectasias subsegmentarias bibasales, mayores a izquierda. No se identifica imágenes de condensación. Leve derrame pleural izquierdo, con densidad líquida, de leve menor magnitud con respecto a estudio previo. Drenaje pleural izquierdo basal posterior, sin cambios de posición. No se observa derrame pleural derecho ni neumotórax. Moderado derrame pericárdico, sin cambios significativos. Persiste el pequeño hematoma mediastínico paracardíaco izquierdo,

Impresión diagnóstica:
Corazón de tamaño aumentado. Prótesis valvular aórtica. Marcapasos sin cambios de posición. Catéter venoso central izquierdo sin cambios de posición. Se ha retirado la sonda enteral. El resto del estudio no muestra cambios significativos para consignar.